Informe de TC de tórax
Hallazgos: Árbol tráqueo-bronquial principal permeable. No se identifica imágenes de condensación. Persiste la opacidad nodular irregular peribronquiolar periférica de 7 mm, en el segmento apical del lóbulo superior derecho (imagen 51), sin cambios. Pequeños nódulos subsólidos de 3mm, 5mm y 6 mm en segmento basal posterior del LII (imagen 251), en segmento superior del LII (imagen 135) y en la língula (imagen 156) respectivamente, sin cambios significativos. El pequeño nódulo en el segmento anterior del lóbulo superior derecho de 2 mm (imagen 96), tampoco muestra cambios. No han aparecido nuevos nódulos. Quiste pulmonar de 13 mm basal derecho, inespecífico, sin cambios. Bandas parenquimatosas de aspecto secuelar post actínico en el pulmón derecho. Superficie pleural sin alteraciones. Corazón de tamaño normal. No se identifica derrame pericárdico. Grandes vasos mediastínicos de calibre y trayecto conservado. Placas de ateroma calcificadas aórticas y en vasos supraaórticos. No se observa adenopatías mediastínicas ni axilares. Tampoco identifico adenopatías en relación a las cadenas mamarias internas. Mastectomía parcial derecha. Esqueleto torácico sin evidencia de lesión infiltrativa evidente.
Impresión: Opacidad nodular focal del lóbulo superior derecho, sin cambios. Pequeños nódulos pulmonares bilaterales estables. Ateromatosis aórtica y de troncos supraaórticos.